TC de tórax
Hallazgos: Árbol tráqueo-bronquial principal permeable. Grandes vasos mediastínicos de trayecto y calibre normal. Pulmones bien insuflados, sin sombras de condensación, con enfisema aislado en ambos lóbulos superiores, sin signos de edema . Nódulo subpleural calcificado de 3 mm en segmento posterior de lóbulo superior derecho Derrame pleural bilateral de leve cuantía en áreas de declive, algo mayor a izquierda. No se observan engrosamientos pleurales. Linfonodos mediastinicos discretamente aumentados de tamaño, paratraqueales, aorto-pulmonares, subcarinales, paracardiaco izquierdo y mamario derecho, siendo el mayor de 12 mm a nivel pretraqueal. Corazón de tamaño normal, con derrame pericárdico de moderada cuantía que se asocia a engrosamiento difuso y realce de la pared del pericardio. Calcificaciones parietales de coronarias derecha e izquierda, y de aorta toráxica
Impresión: Derrame pericárdico moderado, con engrosamiento y realce de la pared del pericardio. Derrame pleural bilateral leve. Adenopatías mediastínicas. Enfisema leve.